DESCRIPCIÓN DE HALLAZGOS:
Examen limitado por artefacto de movimiento e hipoinsuflación pulmonar. Tráquea y vías principales permeables. Opacidades pulmonares en vidrio esmerilado bilaterales, en ambas regiones basales se asocian focos de condensación y asociado a dilatación bronquial, los hallazgos descritos impresionan estar levemente aumentados de tamaño respecto a examen previo. En ambos lóbulos superiores la opacidad en vidrio esmerilado es de predominio subpleural y ha aumentado. No se identifican nuevos focos de condensación. No se identifica derrame pleural ni neumotórax. Linfonodos mediastínicos de tamaño normal. Corazón de tamaño, sin derrame pericárdico. Esófago con sonda enteral cuyo extremo distal se encuentra en primera porción del duodeno.

IMPRESIÓN:
Las opacidades pulmonares han aumentado levemente al comparar con estudio previo. Se sugiere considerar estudio histológico.